Tomografía computada de tórax

Hallazgos:
Examen técnicamente adecuado, con buena opacificación de la arteria pulmonar y sus ramas. Trombo de aspecto agudo en las ramas arteriales para el lóbulo medio, segmento basal lateral del lóbulo inferior derecho y segmento anterior del lóbulo superior izquierdo. Tronco de la arteria pulmonar mide 27 mm. Aumentado de tamaño de la aurícula izquierda. Relación ventrículo derecho/ventrículo izquierdo menor a 1. Aorta de calibre normal, con múltiples placas de ateroma mixtas, varias de superficie irregular protruyendo hacia el lumen en el arco y aorta descendente. No se observan linfonodos mediastínicos mayores a 10 mm, hay algunos parcialmente calcificados. Superficies pleurales y pericardio sin alteraciones. Árbol traqueo bronquial principal permeable. No se observan imágenes de condensación. Atelectasias basales bilaterales subsegmentarias y en LM. Nódulo sólido de 9 mm ubicado peribroncovascular en el segmento anterior del LS derecho, de 9 mm, con broncograma aéreo. Enfisema paraseptal de la región basal del lóbulo medio. Cambios fibróticos periosteofíticos en el LID. Esqueleto torácico sin lesiones destructivas. Secuelas de fracturas en segundo y cuarto arcos costales anteriores derechos. Nódulo hipodenso tiroideo izquierdo de 9 mm. Hernia hiatal por deslizamiento. Mínima dilatación de vía biliar intrahepática central. Imágenes hipodensas periféricas de morfología triangular y bordes irregulares en el parénquima esplénico, compatibles con infartos. Quistes renales bilaterales. Algunas imágenes hipodensas periféricas renales derechas que pudieran corresponder a quistes o a lesiones isquémicas.

Impresión:
Tromboembolismo pulmonar agudo bilateral, sin signos de sobrecarga del ventrículo derecho. Nódulo pulmonar derecho de naturaleza indeterminada. Ateromatosis aórtica, con algunas placas de aspecto vulnerable en arco y aorta descendente. Aumento de tamaño de la aurícula izquierda. Hernia hiatal.